Tomografía computada de tórax

Descripción de hallazgos:
Árbol traqueobronquial principal permeable. No se observa focos de condensación. Nódulo sólido de 3 mm en el segmento anterior del LSI (imagen 110), sin cambios. No han aparecido nuevos nódulos. Banda atelectásica adyacente a la cisura mayor izquierda, estable. Superficies pleurales y pericardio sin alteraciones. Corazón de tamaño normal. Grandes vasos mediastínicos de trayecto y calibre conservados. No se observa linfonodos mediastínicos o hiliares aumentados de tamaño. Pequeña lesión hipodensa de 6 mm en el segmento IVa hepático, de aspecto quístico, estable desde 2015. No se identifican lesiones óseas destructivas. Prótesis glenohumeral izquierda.

Impresión diagnóstica:
Estabilidad del pequeño nódulo pulmonar superior izquierdo. Pequeño quiste hepático.